Hallazgos: Árbol traqueo-bronquial principal permeable, con engrosamiento difuso de la pared bronquial. Opacidades reticulares periféricas con escasas bronquiolectasias por tracción en lóbulos inferiores y língula principalmente. La estimación visual de extensión es de 5%. Leve enfisema paraseptal. No se observa panalización. Fibrosis cortical periosteofitos en el segmento basal medial del LID. No se observan nódulos pulmonares sospechosos. Superficies pleurales y pericardio sin alteraciones. Leve aumento de tamaño del tronco de la arteria pulmonar, mide 30 mm, con una relación aorta/arteria pulmonar mayor a 1. El resto de grandes vasos mediastínicos de calibre y trayecto conservado. Calcificaciones parietales del arco aórtico y la aorta descendente. Adenopatía paratraqueal alta derecha de 11 mm en el eje corto y otra subaórtica del mismo tamaño. Pequeña hernia hiatal por deslizamiento. Aumento de tamaño de la glándula tiroides a expensas de nódulo en el lóbulo tiroideo izquierdo. Cambios degenerativos en columna dorsolumbar. No se observan lesiones infiltrativas evidentes.
Impresión diagnóstica: Sin evidencias de diseminacion torácica de enfermedad de base. Enfermedad pulmonar difusa, de leve profusion y con escasos elementos de fibrosis (patrón indeterminado). Leve enfisema paraseptal. Ateromatosis aórtica. Nódulo tiroideo izquierdo.